Tomografía computada de tórax

Descripción de hallazgos:
La medición del calcio coronario es de 1 UA (Unidades de Agatson) que se ubica en el percentil 71 para su edad. Grandes vasos mediastínicos de calibre y trayecto conservados. Ateromatosis calcificada del arco aórtico. Corazón de tamaño normal. No se identifica derrame cardíaco. Parénquima pulmonar visible sin alteraciones significativas.